TC de tórax

Descripción de hallazgos:
Árbol traqueo-bronquial principal permeable. No se observa imágenes de condensación ni nódulos sospechosos. Superficies pleurales y pericardio sin alteraciones. Corazón de tamaño normal. Grandes vasos mediastínicos de trayecto y calibre normales. Adenopatía prevascular de 10 mm, no visible en estudio previo. La adenopatía de la cadena mamaria interna izquierda se aprecia de leve mayor tamaño, actualmente mide 8 mm. También hay otras pequeñas adenopatías en la cadena mamaria interna derecha de 6 mm. No se identifica adenopatías axilares. Esqueleto torácico sin lesiones traumáticas ni infiltrativas evidentes. Se han retirado los reservorios de quimioterapia. Implantes mamarios bilaterales, con algunas lobulaciones, sin líquido periprotésico.

Impresión:
Adenopatía mediastínica prevascular, de reciente aparición. Pequeñas adenopatías en cadenas mamarias internas.